TOMOGRAFÍA COMPUTADA DE TÓRAX

DESCRIPCIÓN DE HALLAZGOS:
Aorta ascendente y descendente de calibre normal, miden 36 y 26 mm respectivamente. No se observan flaps de disección, úlceras penetrantes ni hematomas intramurales. Ateromatosis de la aorta descendente y la aorta abdominal, en esta última se observan algunas placas irregulares, al igual que en las arterias iliacas Ateromatosis cálcica de arterias coronarias. Calcificaciones valvulares mitroaórticas. No se observan defectos de llene en el árbol arterial pulmonar compatibles con trombos. Tronco de la arteria pulmonar de 24 mm de diámetro. Cámaras cardiacas de tamaño conservado, con relación VD/VI < 1. Grandes vasos mediastínicos sin alteraciones. No se observan linfonodos mediastínicos aumentados de tamaño. Superficies pleurales y pericardio sin alteraciones. Árbol traqueo-bronquial principal permeable. Pulmones adecuadamente insuflados, sin imágenes de condensación ni nódulos. Quiste de aspecto simple en el riñón izquierdo

IMPRESIÓN:
Examen sin evidencias de sindrome aórtico agudo. Ateromatosis de la aorta toráxica y abdominal Ateromatosis cálcica de arterias coronarias.